Informe de TC de tórax

Hallazgos:
Árbol traqueo bronquial principal permeable. No se observa focos de condensación. Persiste patrón de atenuación en mosaico de perfusión, con signos de atrapamiento aéreo en la adquisición en expiración, sin cambios significativos con respecto al estudio previo. Atelectasia y bronquiectasias de aspecto residual del segmento medial del lóbulo medio. Atelectasias subsegmentarias en la língula No se observa derrame pleural. Corazón de tamaño normal. No se observa derrame pericardico. Grandes vasos mediastínicos de trayecto normal. El tronco de la arteria pulmonar mide 36 mm de diámetro. También se observa aumento del diámetro de las arterias interlobares, sin cambios significativos. Placas calcificadas aórticas. No se observa linfonodos mediastínicos aumentados de tamaño. Esqueleto torácico sin lesiones óseas infiltrativas ni traumáticas evidentes. Electrodos epipericárdicos. Cambios quirúrgicos en mediastino anterior. Suturas metálicas esternales.

Impresión diagnóstica:
Signos de hipertensión pulmonar. Ateromatosis aórtica.